Tomografía computada de tórax
Hallazgos: Tráquea y bronquios principales permeables. Fino retículo subpleural basal y asimétrico de predominio en segmentos basales del lóbulo inferior izquierdo y língula, donde se a asocia tenue vidrio esmerilado, algunas bronquioloectasias por tracción y bandas parenquimatosas subpleurales .No se observa panalización. No se identifican imágenes de condensación. Pequeños nódulos pulmonares bilaterales en ambos lóbulos superiores de hasta 3 mm, algunos agrupados. Granulomas pulmonares calcificados bilaterales. Placas pleurales parcialmente calcificadas, localizadas en superficies pleurales diafragmáticas y en pleura parietal en forma bilateral. No se observa derrame pleural ni pericárdico. Corazón de tamaño normal. Tenues calcificaciones en arterias coronarias. Tronco de la arteria pulmonar de calibre normal, mide hasta 29 mm, con relación AP/Ao menor de 1. Aorta torácica de calibre normal, con algunas placas de ateroma calcificadas en las paredes. No se identifican linfonodos mediastínicos aumentados de tamaño. No se observan lesiones óseas destructivas evidentes en el esqueleto torácico. Cambios degenerativos de la columna dorsal.
Impresión: Placas pleurales diafragmáticas y parietales sugerentes de exposición al asbesto. Signos de enfermedad pulmonar intersticial con mayor compromiso basal izquierdo e incipientes elementos de fibrosis, de carácter indeterminado, dado hallazgos pudieran estar en contexto de enfermedad relacionada al asbesto. Ateromatosis aortocoronaria.